TC de tórax
Hallazgos: Desviación de la tráquea a izquierda con leve disminución del calibre de la región subglótica. Disminución de volumen y opacidades lineales cicatriciales en ambos lóbulos superiores con algunas bronquiectasias asociadas. También se observa disminución de volumen y bronquiectasias cilíndricas en el lóbulo medio. En el lóbulo superior derecho se observa una imagen quística de pared fina y ubicación central que mide en 6 cm de diámetro, y que impresiona comunicado con la vía aérea central. No se observan cambios inflamatorios o lesiones nodulares a este nivel. No se identifican focos de condensación o nódulos definidos. Áreas de menor atenuación en el parénquima que sugiere atrapamiento aéreo. No hay evidencias de derrame pleural. Corazón levemente dilatado. Arteria pulmonar de 33 mm con una relación aortopulmonar conservada. Aorta de calibre normal, elongada, con placa ateroma calcificada las paredes. Tronco vasculares supraaórticos elongados. No se identifican adenopatías en mediastino. Esófago con ascenso unión esofagogástrica, con caracteres de hernia hiatal. Glándula tiroides de contornos lobulados y nódulo hipodenso en el lóbulo izquierdo de 13 mm. Múltiples fracturas costales izquierdas consolidadas, así como escapular y clavicular ipsilateral . Leve espondilosis de la columna dorsal.
Impresión diagnóstica: Disminución de volumen y bandas cicatriciales en los lóbulos superiores y lóbulo medio. Bronquiectasias asociadas. Quiste del espacio aéreo en el lóbulo superior derecho. Signos sugerentes de atrapamiento aéreo. Aumento de calibre de la arteria pulmonar. Leve disminución de calibre de la tráquea subglótica. Aterosclerosis aórtica